Hallazgos: Árbol tráqueo-bronquial principal permeable. Grandes vasos mediastínicos de trayecto y calibre normal. El tronco de la arteria pulmonar mide 28 mm, la aorta ascendente 32 mm y la descendente 29 mm. Pulmones bien insuflados, sin imágenes de condensación ni nódulos mayores a 2 mm. No se observa derrame pleural ni pericárdico. No se observa linfonodos mediastínicos aumentados de tamaño. Corazón de tamaño normal. En el esqueleto óseo se observa importante aumento del número y cantidad de las lesiones escleróticas, de aspecto metastásico, en la columna vertebral, costales, esternón y escápula derecha, respecto al examen previo.
Impresión: Aumento de las lesiones óseas compatibles con implantes secundarios.